Informe de TC de tórax
Hallazgos: Arbol tráqueo bronquial principal permeable. Banda atelectásica del ápex del lóbulo superior izquierdo. Se observan al menos 9 nódulos pulmonares de aspecto indeterminado. A derecha se observa tres nódulos de 2 mm. dos ubicados en el segmento anterior y uno en el posterior del lóbulo superior. A izquierda un nódulo de 6 mm. ubicado en el segmento anterior del lóbulo superior y 5 nódulos de 1 a 2 mm. ubicados en el segmento antero-medial del lóbulo inferior. No se observa derrame pleural. Estructuras vasculares mediastínicas sin alteraciones. Placas calcificadas en las paredes aorticas. Corazón de tamaño normal. Calcificaciones en arterias coronarias. La 12° vértebra, presenta un foco de esclerosis nodular de 8 mm, ubicado en el aspecto posterior izquierdo. No se observan linfonodos mediastínicos mayores a 10 mm.
Impresión diagnóstica: Nódulos pulmonares y nódulo esclerótico vertebral de aspecto indeterminado. Bandas de aspecto residual en el lobulo superior izquierdo, posiblemente secuelas de neumonitis actínica.